TC de tórax

Descripción de hallazgos:
Vía aérea principal permeable. No se observan focos de condensación. Nódulo de 4 mm en el segmento apical del lóbulo superior derecho (Imagen 38). Nódulo de 4 mm en el segmento basal posterior del lóbulo inferior derecho (Imagen 120). Nódulo de 3 mm en el segmento ápico posterior del lóbulo superior izquierdo (Imagen 29). Nódulo de 4 mm en el segmento basal lateral del lóbulo inferior izquierdo (Imagen 85). Nódulo calcificado de 4 mm en el segmento basal posterior del lóbulo inferior izquierdo, benigno (Imagen 109). Atelectasias subsegmentarias bibasales. Superficies pleurales lisas. No hay derrame pleural. Corazón de tamaño normal. Calcificaciones de la válvula aórtica. Calcificaciones coronarias. Grandes vasos del mediastino permeables, de calibre normal. Gran masa cervical inferior derecha sólida, de aparente origen tiroideo, cuyas dimensiones están descritas en tomografía computada de cuello contemporánea, que desvía la tráquea hacia la izquierda, con extensión intratorácica hasta inmediatamente inferior a la primera costilla, que además desplazada hacia posterior la AC común derecha, que se encuentra permeable. No hay representación de la vena yugular interna derecha. Adenopatías cervicales inferiores bilaterales y retrotraqueal superior de hasta 11 mm.. Espondilosis, discopatía degenerativa y artrosis facetaria multisegmentaria. No se observan lesiones óseas destructivas. Hernias de Bochdalek bilaterales, con contenido adiposo. Signos de nefropatía crónica izquierda y foco de adelgazamiento del parénquima renal derecho de aspecto cicatricial.

Impresión:
Masa cervical inferior derecha, probablemente de origen tiroideo, con extensión intratorácica, de aspecto neoplásico. Nódulos pulmonares bilaterales de naturaleza indeterminada. Adenopatías cervicales inferiores y retrotraqueal. Ateromatosis coronaria.